TOMOGRAFÍA COMPUTADA DE TÓRAX
HALLAZGOS: Árbol traqueo bronquial principal permeable. Divertículo traqueal posterolateral derecho de 6 mm. Múltiples nódulos pulmonares de distribución aleatoria bilaterales, ya evidentes en estudio previo, que han aumentado de tamaño respecto de examen previo. A modo de ejemplo, dos nódulos del segmento lateral del lóbulo medio han confluido formando una opacidad alargada de 15 mm y un nódulo en el segmento apicoposterior de lóbulo superior izquierdo de 4 mm actualmente mide 8 mm (imagen 87). Ha aparecido un nódulo sólido de 6 mm en el segmento medial del lóbulo medio (imagen 137). No se observa imágenes de condensación. Superficies pleurales y pericardio sin alteraciones. Corazón de tamaño normal. Grandes vasos mediastínicos de trayecto y calibre normales. No se observa linfonodos mediastínicos aumentados de tamaño. Esqueleto torácico sin lesiones traumáticas ni destructivas. Reservorio de quimioterapia en tercio superior del hemitórax derecho, con extremo distal en vena cava superior.
IMPRESIÓN: Nódulos pulmonares bilaterales compatibles con implantes secundarios, de mayor tamaño que en examen previo.